Tomografía computada de tórax

Descripción de hallazgos:
Árbol tráqueo-bronquial principal permeable. Grandes vasos mediastínicos de trayecto y calibre normal. El tronco de la arteria pulmonar mide 29 mm, la aorta ascendente 33 mm y la descendente 25 mm. Pulmones bien insuflados, sin imágenes de condensación ni nódulos mayores a 2 mm. Bandas atelectásicas bibasales, la mayor a derecha. No se observa derrame pleural. No se observa linfonodos mediastínicos aumentados de tamaño. Corazón de tamaño normal. Esqueleto óseo torácico sin alteraciones.

Impresión:
Pequeñas atelectasias bilaterales. Resto del examen sin hallazgos significativos.